TC DE TÓRAX
HALLAZGOS: Árbol traqueo-bronquial principal permeable, con algunas lesiones en el lumen traqueal. Leve engrosamiento del intersticio axial. Pulmones adecuadamente insuflados, sin imágenes de condensación ni nódulos mayores de 6 mm de diámetro. Superficies pleurales y pericardio sin alteraciones. Corazón de tamaño normal. Grandes vasos mediastínicos de trayecto y calibre normales. Ateromatosis aórtica calcificada. No se observan linfonodos mediastínicos mayores de 10 mm de diámetro menor. Esqueleto torácico sin lesiones traumáticas ni destructivas evidentes.
IMPRESIÓN: Engrosamiento del intersticio axial, inespecífico. Ateromatosis aórtica calcificada.